Tomografía computada de tórax

Hallazgos:
Tráquea y bronquios principales permeables. En el parénquima pulmonar no se observan focos de condensación ni nódulos. Atelectasias subsegmentarias bibasales. No se identifica derrame pleural. Corazón de tamaño conservado. Leve cantidad líquido pericárdico. Aumento de diámetro del tronco pulmonar, mide 31 mm. Aorta de calibre conservado. No se identifican linfonodos mediastínicos, hiliares ni axilares aumentados de tamaño. No se observan lesiones óseas infiltrativas. Leve acuñamiento anterior del cuerpo vertebral T11. Disminución de la densidad hepática difusa, compatible con esteatosis. Esplenomegalia.

Impresión:
Leve dilatación del tronco pulmonar.